Informe de TC de tórax

Hallazgos:
Árbol tráqueo bronquial principal permeable. No observo focos de condensación. Banda atelectásica subsegmentaria en el lóbulo inferior izquierdo y língula. No observo nódulos pulmonares sospechosos. Superficie pleural sin alteraciones. Corazón de tamaño normal. Grandes vasos mediastínicos de calibre y trayecto normales. No observo linfonodos mediastínicos aumentados de tamaño. Enfermedad ateromatosa aórtica no calcificada. Esqueleto torácico sin lesiones infiltrativas ni traumáticas evidentes.

Impresión:
Examen sin evidencias de diseminación intratorácica de primario conocido.